Informe de TC de tórax

Hallazgos:
Árbol tráqueo-bronquial principal permeable, con paredes bronquiales calcificadas. Grandes vasos mediastínicos de trayecto y calibre normal. Pulmones bien insuflados, sin imágenes de condensación. Dos nódulos en LSI el mayor de ellos mide hasta 10 mm con calcificación uniforme, retraccion del parenquima adyacente y bronquiectasias cilindricas por traccion, ademas de pequeños nódulos satélite. Nodulo en vidrio esmerilado de 5 mm en segmento basal posterior del LID No se observa derrame pleural. No se observa linfonodos mediastínicos aumentados de tamaño. Corazón de tamaño normal. Placas de ateroma calcificadas en arco aórtico y arterias coronarias. Cambios degenerativos columna dorsal.

Impresión:
Nódulos en LSI de características benignas, compatible con granulomas calcificados. Diminuto nodulo indeterminado del LID. Ateromatosis aórtica y de arterias coronarias.